INFORME DE TC DE TÓRAX
HALLAZGOS: Examen técnicamente adecuado, con buena opacificación de la arteria pulmonar y sus ramas. No se observan defectos de llene en el árbol arterial pulmonar compatibles con trombos. Tronco de la arteria pulmonar de 29 mm de diámetro. Cámaras cardiacas de tamaño conservado, con relación VD/VI < 1. No se observa derrame pericárdico. Grandes vasos mediastínicos de trayecto de calibre conservado. Falta de representación de la vena yugular derecha en su segmento distal, con material hipodenso en su interior compatible con trombos. No se observa adenopatías mediastínicas. Derrame pleural laminar bilateral. Vía aérea principal permeable, con tubo traqueal en posición baja a 1 cm la carina. Disminución de los focos de condensación peribroncovasculares, actualmente se identifican algunas imágenes de relleno alveolar, áreas de vidrio esmerilado difuso y opacidades centrolobulillares con morfología “árbol en brote”, de predominio en el hemicampo pulmonar derecho. Disminución de la lesión nodular cavitada del lóbulo superior izquierdo, actualmente mide 20 mm en su eje mayor(antes 24 mm). Catéter yugular derecho con extremo distal insinuado en aurícula derecha. Sonda enteral avanzada a abdomen. Resto del estudio sin nuevos hallazgos de relevancia para consignar.
IMPRESIÓN: Examen sin evidencias de tromboembolismo pulmonar. Dudosa trombosis de la vena yugular derecha en su segmento inferior. Disminución de los focos de condensación bilaterales, persistiendo mayor componente inflamatorio-infeccioso en el hemitórax derecho. Tubo traqueal en posición baja. Resto del estudio sin cambios significativos.